HALLAZGOS:
Árbol tráqueo-bronquial principal permeable. Grandes vasos mediastínicos de trayecto y calibre normal. Ateromatósis aórtica y arterias coronarias. Pulmones bien insuflados, sin imágenes de condensación. Opacidad aplanada en plano de la cisura menor derecha, de aspecto nodular en cortes axiales. Nódulo sólido subpleural en segmento lateral del lóbulo medio de 4mm. Bandas atelectásicas subsegmentarias basales izquierdas, que deben corresponder a opacidad descrita en radiografia. No se observa derrame pleural. No se observa linfonodos mediastínicos aumentados de tamaño. Corazón de tamaño normal. Estereotomía media con alambres de cerclaje continuos. Cambios postquirúrgicos de cirugía de revascularización miocárdica.

IMPRESIÓN:
Nódulo pulmonar derecho de aspecto benigno. Ateromatósis cálcica de la aorta y arterias coronarias. Atelectasias.